Informe de TC de tórax
Hallazgos: Árbol tráqueo-bronquial principal permeable. Grandes vasos mediastínicos de trayecto y calibre normal. Pequeños nódulos pulmonares bilaterales, sin variaciones, salvo uno en el segmento basal posterior del lobulo inferior derecho (de 2 mm aumento a 4 mm. No han aparecido nuevos nódulos pulmonares. No se observa linfonodos mediastínicos aumentados de tamaño. Corazón de tamaño normal. Catéter de quimioterapia con su extremo distal en vena cava superior.
Impresión diagnóstica: Pequeños nódulos pulmonares de naturaleza indeterminada. Aumento de tamaño de uno de ellos.